TC DE TÓRAX
HALLAZGOS: Árbol traqueo-bronquial principal permeable. Opacidades parenquimatosas en vidrio esmerilado periféricas bilaterales, algunas de ellas condensantes, más acentuados a derecha y de predominio en lóbulos superiores. No se identifican nódulos sospechosos. Superficies pleurales y pericardio sin alteraciones. Corazón de tamaño normal. Grandes vasos mediastínicos de trayecto y calibre normales. No se observan linfonodos mediastínicos aumentado de tamaño. Esqueleto torácico sin lesiones de aspecto agresivo.
IMPRESIÓN: Compatible con neumonía con patrón típico para COVID-19.